Tomografía computada de tórax
Hallazgos: Examen técnicamente adecuado, con buena opacificación de la arteria pulmonar y sus ramas. No se observan defectos de llene en el árbol arterial pulmonar compatibles con trombos. Tronco de la arteria pulmonar de 26 mm de diámetro. Cámaras cardiacas de tamaño conservado, con relación VD/VI < 1. Grandes vasos mediastínicos sin alteraciones. No se observan linfonodos mediastínicos aumentados de tamaño. Superficies pleurales y pericardio sin alteraciones. Árbol traqueo-bronquial principal permeable, con secreciones traqueales. Múltiples nódulos pulmonares distribuídos al azar de hasta 14 mm. Enfisema centrolobulillar y paraseptal. Opacidades lineales de aspecto residual en el segmento lateral del lóbulo medio. Esqueleto torácico sin lesiones traumáticas ni infiltrativas evidentes. En cortes de abdomen superior se observan quistes renales derechos de 63 y 17 mm.
Impresión: Examen sin evidencias de tromboembolismo pulmonar. Nódulos pulmonares bilaterales que impresionan corresponder a implantes secundarios. Enfisema centrolobulillar y paraseptal. Quistes renales derechos.